Informe de TC de tórax
Descripción de hallazgos: Vía aérea principal permeable. Leve enfisema pulmonar paraseptal. Enfermedad pulmonar intersticial caracterizada por retículo subpleural de predominio basal, sin panalización, con aisladas bronquiolectasias por tracción en lóbulo medio y língula y algunos de los focos de vidrio esmerilado peribroncovasculares en el lóbulo superior izquierdo, hallazgos que han permanecido en general estables, salvo pequeños tenues focos de vidrio esmerilado nuevos en el lóbulo inferior izquierdo. Opacidad pulmonar focal mixta peribroncovascular en el lóbulo superior izquierdo, segmento anterior, de similar tamaño y morfología, mide 19 mm en su eje mayor en el plano axial. No se observa derrame pleural. Grandes vasos mediastínicos de calibre normal, calcificaciones parietales aórticas en troncos supraaórticos. J, de tamaño de la glándula tiroides. Corazón de tamaño normal, mínimo derrame pericárdico. No se observaron adenopatías y y lesiones óseas de aspecto agresivo.
Impresión: Enfisema pulmonar y enfermedad pulmonar intersticial, con patrón indeterminado para neumonía intersticial usual, estable respecto a último control. Opacidad pulmonar focal del lóbulo superior izquierdo, sin cambios significativos. Ateromatosis aórtica. Bocio difuso leve. Mínimo derrame pericárdico.